HALLAZGOS: Adecuado contraste de arteria pulmonar y ramas segmentarias. Defectos de llene centrales en rama segmentaria y ramas subsegmentarias apicales del lóbulo superior derecho compatibles con trombos. Arteria pulmonar de calibre normal, mide 26 mm. Corazón de tamaño conservado, con una relación VD/VI mayor a 1. Derrame pericárdico laminar. Aorta permeable y de calibre normal. Linfonodos mediastínicos de tamaño normal. Árbol tráqueo-bronquial principal permeable. No se observa focos de condensación. No se observa derrame pleural ni neumotórax.
IMPRESIÓN: Tromboembolismo pulmonar segmentario y subsegmentario apical derecho. Leve aumento de tamaño del ventrículo derecho y derrame pericárdico laminar.